Hallazgos: Árbol tráqueo-bronquial principal permeable. No se observan focos de condensación ni nódulos mayores de 4 mm. Pequeño foco de vidrio esmerilado peribronquial apical izquierdo, inespecífico. Superficies pleurales y pericardio sin alteraciones. Corazón de tamaño normal. No se observan linfonodos mediastínicos aumentados de tamaño. Esqueleto torácico óseo sin lesiones traumáticas ni infiltrativas.
Impresión: Pequeño foco de vidrio esmerilado superior izquierdo, con mayor probabilidad inflamatorio.